Hallazgos: Importante cardiomegalia, a expensas de la aurícula izquierda fundamentalmente. Gruesas calcificaciones pericárdicas. Importante dilatacion del seno coronario. Prótesis valvular mitral. El tronco de la arteria pulmonar se observa discretamente dilatado. (3,1 cm). Calcificaciones nodulares en ambos pulmones, más numerosos en las bases. Septos interlobulillares engrosados en las bases, particularmente a izquierda. Atelectasia compresiva del parénquima pulmonar del lobulo inferior derecho, secundario al importante aumento de volumen de la aurícula izquierda. Pequeños quistes pulmonares con contenido aéreo, en el lobulo superior e inferior izquierdo. Arbol traqueobronquial principal permeable. Numerosos linfonodos mediastínicos discretamente aumentados de tamaño. Nodulo de 1,7 cm de diámetro en el cuerpo de la glandula SSRR derecha, con densidad grasa. Adyacente a ella se observa se observa una masa de 4 cm de diámetro, heterogénea y con áreas de densidad grasa en su espesor, que aparentemente también se origina en la glándula SSRR.
Impresión diagnóstica: Leve dilatación del tronco de la arteria pulmonar ¿hipertensión pulmonar? Imágenes compatibles con mielolipomas de la glándula SSRR derecha. .